TC de tórax

Descripción de hallazgos:
Examen técnicamente adecuado, con buena opacificación de la arteria pulmonar y sus ramas. No se observan defectos de llene en el árbol arterial pulmonar compatibles con trombos. Tronco de la arteria pulmonar de 34 mm de diámetro. Cámaras cardiacas de tamaño conservado, con relación VD/VI < 1. Grandes vasos mediastínicos de trayecto conservado. Ateromatosis cálcica en el arco aórtico, en la subclavia izquierda y en ramas coronarias izquierdas. No se observan linfonodos mediastínicos aumentados de tamaño. Leve derrame pleural a derecha. y pericardico. Árbol traqueo-bronquial principal permeable. Han aumentado las extensas opacidades multifocales en vidrio esmerilado algunas más confluentes, con discreto respeto subpleural, que comprometen todos los lóbulos pulmonares, de predominio en el pulmón derecho. En los cortes abdominales evaluables destaca aumento del diámetro de la vena porta, con ingurgitación de las venas hepáticas. Además de esplenomegalia con tres lesiones esplénicas, la de mayor tamaño mide 72 mm, de bordes bien definido. Lesión de aspecto quístico, de 37 mm que podría ser depender del riñón izquierdo. Se observa líquido libre abdominal. Compromiso infiltrativo difuso de la estructura ósea con lesiones líticas en cuerpos vertebrales dorsales, sin cambios significativos con estudios previos.

Impresión diagnóstica:
Examen sin evidencias de tromboembolismo pulmonar ni evidencias de sangrado de arterias bronquiales. Aumento del patrón en vidrio esmerilado multifocal con áreas confluentes cuyo diagnóstico diferencial sigue incluyendo infección por germen oportunista o hemorragia alveolar. Leve derrame pleural derecho y pericárdico. Dilatación del tronco arterial pulmonar, sin cambios. Esplenomegalia con tres lesiones focales que pudiesen corresponder a hemangiomas. Se sugiere estudio dirigido. Signos de hipertensión portal. Lesión de aspecto quístico que impresiona depender del riñón izquierdo. Se sugiere estudio dirigido. Ascitis.